Informe de TC de tórax

Hallazgos:
Árbol traqueobronquial permeable. Masas y opacidades de tejido sólido mal definidas, con realce heterogéneo en los hilios pulmonares, que se extienden por el tejido peribroncovascular segmentario y subsegmentario de los lóbulos superiores e inferior izquierdo, destacando una masa de 32 mm en el segmento superior de LII. Engrosamiento septal liso interlobulillares en los lóbulos superiores, de predominio izquierdo. Algunos nódulos pulmonares sólidos de hasta 9 mm, destacando en el segmento lateral del lóbulo medio (imagen 79), segmento basal lateral de LID (imagen 99) y segmento anterior de LSI (imagen 50). Adenopatías prevasculares y paratraqueales derechas superiores e inferiores, de hasta 18 mm. Adenopatías hiliares bilaterales de hasta 22 mm. No se observa derrame pleural. Corazón de tamaño normal. Placas calcificadas en aorta torácica y troncos supraaórticos. No se observa lesiones destructivas categóricas del esqueleto torácico.

Impresión:
Masas, opacidades sólidas, nódulos pulmonares bilaterales y adenopatías hiliares y mediastínicas compatibles con compromiso secundario de enfermedad de base. Engrosamiento septal de los lóbulos superiores, que puede corresponder a edema intersticial o a linfangitis carcinomatosa. Ateromatosis aórtica calcificada.